Informe de TC de tórax
Hallazgos: Tubo traqueal bien posicionado. Atelectasia y condensación en el lóbulo inferior izquierdo con broncograma aéreo en su espesor, sin signos de necrosis. Bandas atelectásicas basales derechas. Leve derrame pleural izquierdo con densidad en rango líquido, sin evidente engrosamiento pleural. En el resto del parénquima se observa aumento de atenuación en vidrio esmerilado de distribución centrolobulillar. Grandes vasos del mediastino de trayecto y calibre conservado. Vía venosa con extremo en vena cava superior. Corazón aumentado de tamaño a expensas principalmente de las cavidades izquierdas. Prótesis valvular aórtica. No se observa derrame pericárdico. Ateroesclerosis aórtica y coronaria. Linfonodos hiliares y mediastínicos de tamaño normal. Suturas metálicas esternales.
Impresión diagnóstica: Condensación en el lóbulo inferior izquierdo y leve derrame pleural. Aumento de atenuación en vidrio esmerilado centrolobulillar bilateral, de aspecto inflamatorio. Cardiomegalia. Ateroesclerosis aórtica y coronaria.